Informe de TC de tórax

Hallazgos:
Árbol tráqueo-bronquial principal permeable. Leve dilatación bronquial y fenómenos de impactación mucosa en la vía aérea periférica de los lóbulos superiores. No se observa focos de condensación pulmonar. Opacidad nodular focal de 7 mm en el segmento basal posterior del lóbulo inferior izquierdo (imagen 217). Pequeños nódulos pulmonares derechos de hasta 3 mm. Pleura y pericardio sin alteraciones. Corazón de tamaño normal. Grandes vasos mediastínicos de calibre y trayecto habituales. Ateromatosis aórtica y coronaria. Linfonodos mediastínicos hiliares menores a 10 mm. No se observa lesiones óseas destructivas.

Impresión:
Opacidad pulmonar focal en el lóbulo inferior izquierdo. Se sugiere controlar en tres meses. Ateromatosis aorto-coronaria.